Tomografía computada de tórax

Descripción de hallazgos:
Examen técnicamente adecuado, con buena opacificación de la arteria pulmonar y sus ramas. Se observan defectos de llene compatible con trombos en tronco común derecho, tronco interlobar, ramas basales y ramas para ambos segmentos del lóbulo medio. A izquierda se observan defectos de llene en ramas para segmentos basal posterior y basal lateral. Tronco de la arteria pulmonar de 26 mm de diámetro. Relación VD/VI menor 1. Ambos valores en rango normal. Grandes vasos mediastínicos sin alteraciones. No se observan linfonodos mediastínicos aumentados de tamaño. Corazón de tamaño normal. Árbol traqueo-bronquial principal permeable. Pulmones adecuadamente insuflados. Condensación en segmento medial del lóbulo medio.

Impresión:
Tromboembolismo pulmonar bilateral, sin signos de sobrecarga cardiaca derecha. Condensación en segmento medial del lóbulo medio que puede corresponder a región de infarto pulmonar.